INFORME DE TC DE TÓRAX
ANTECEDENTES CLÍNICOS: CA pulmonar etapa IV. Metástasis óseas y suprarrenal. Se cuenta con exámenes previos para comparar.
HALLAZGOS: Enfisema pulmonar sin cambios. No se observan nódulos pulmonares. Persiste un engrosamiento pleural en el lado izquierdo y leve derrame, que no ha cambiado significativamente en los controles de agosto y noviembre. Corazón y grandes vasos sin variaciones. No se observan adenopatías hiliares o mediastínicas. Engrosamiento cortical de vértebras en el lado izquierdo y fractura consolidada de la séptima costilla izquierda, presente en estudios previos.